Hallazgos:
Se ha instalado una endoprótesis aórtica con extremo proximal inmediatamente distal a la emergencia del tronco común de arteria carótida izquierda y braquicefálica derecha, y extremo distal a nivel T7-T8. La endoprótesis excluye el lumen falso en este segmento, pero se va contrastando en forma retrógrada y progresivamente hasta llenarlo completamente. Menor calibre de la aorta descendente proximal respecto al previo, mide 38 mm. A distal persiste el flap de disección con lumen falso permeable, con extensión hacia la AMS y a la aorta abdominal infrarrenal sin visualizar punto de salida en este estudio. Se observa un punto de reentrada en el flap de disección a nivel de la emergencia de la arteria renal izquierda. Trombo parcialmente oclusivo y de aspecto agudo en la emergencia de la arteria subclavia izquierda no visualizado en estudio previo, de aproximadamente 7 mm de longitud, con buena opacificación de la arteria hacia distal. También hay menor representación de arterias intercostales y bronquiales en el trayecto de la endoprótesis respecto a estudio previo, que sin embargo, se contrastan en la fase más tardía de la adquisición. Catéteres venosos yugulares bilaterales con extremo distal en vena cava superior. Cámaras cardíacas de tamaño normal. Pericardio fino. Calcificaciones coronarias. Tronco de la arteria pulmonar mide 28 mm. Ha aparecido derrame pleural bilateral leve, mayor a derecha. No se observa adenopatías mediastínicas. Vía aérea central permeable. Severo enfisema pulmonar sin cambios. Atelectasias subsegmentarias pasivas de lóbulos inferiores. Aumento difuso de la densidad pulmonar, con presencia de opacidades en vidrio esmerilado predominantemente periféricas que comprometen todos los lóbulos pulmonares. Tenue engrosamiento septal liso periférico mayor en segmentos anteriores de lóbulos superiores. No se observa lesiones óseas de aspecto agresivo.

Impresión:
Control de disección aórtica Standford B tratada con endoprótesis, con llenado retrógrado del lumen falso y punto de reentrada a nivel de la emergencia de arteria renal izquierda. Trombo agudo parcialmente oclusivo en la emergencia de la arteria subclavia izquierda y retardo en la opacificación de arterias intercostales superiores y bronquiales, respecto a estudio previo. Ha aparecido derrame pleural bilateral leve, mayor a derecha, y algunos signos de congestión. Aumento de las opacidades en vidrio esmerilado, hallazgo sugerente de neumonía por COVID-19. Resto sin cambios significativos.